Tomografía computada de tórax
Hallazgos: Derrame pleural izquierdo de moderada cuantía. Se observa realce de las hojas pleurales con el medio de contraste. Foco de condensación periférico en el lóbulo inferior izquierdo posiblemente con fenómenos de atelectasia pasiva secundaria al derrame. En el lóbulo inferior derecho se observa algunos focos pequeños de atenuación en vidrio esmerilado. El árbol tráqueo bronquial principal se observa permeable. Las estructras vasculares mediastínicas no presentan alteraciones. No se observan linfonodo mediastínicos aumentados de tamaño. Cámaras cardíacas de tamaño dentro de rangos normales. Calcificaciones en arterias coronarias. Calcificaciones en las paredes de la arteria subclavía izqquierda.
Impresión: Derrame pleural izquierdo. Por el realce de las hojas pleurales posiblemente corresponde a un exudado ¿empiema? Las opacidades en vidrio esmerilado en el lóbulo inferior derecho pueden corresponder a focos infecciosos .